Tomografía computada de tórax

Hallazgos:
Se logra adecuada opacificación de tronco de arteria pulmonar y sus ramas principales. No se observan defectos de llene sugerentes de trombosis. El tronco de la arteria pulmonar de calibre normal, mide hasta 16 mm. Relación del diámetro ventrículo derecho-ventrículo izquierdo menor a uno. Aorta ascendente de calibre normal, mide hasta 19 mm. Aorta descendente de calibre normal, mide hasta 14 mm. No se observan focos de condensación. No se observan adenopatías mediastínicas. Corazón de tamaño normal.

Impresión:
Examen negativo para TEP.